Informe de TC de tórax

Hallazgos:
Tráquea y bronquios principales permeables. Algunas bronquiectasias cilíndricas en lóbulo superior derecho y en ambos lóbulos inferiores. Engrosamientos pleuro apicales bilaterales, inespecíficos. No se observan imágenes de condensación. Nódulo sólido paracisural en segmento anterior del lóbulo superior derecho de 7 mm (imagen 126). No se observan otros nódulos pulmonares mayores de 4 mm. Nódulos calcificados izquierdos (imágenes 43 y 115), benignos. Grandes vasos mediastínicos de calibre conservado. Escasas calcificaciones parietales en aorta descendente. Pericardio sin alteraciones. Calcificación pleural en relación al segmento anterior del lóbulo superior izquierdo, que puede ser de origen residual. No se observa derrame pleural Corazón de tamaño normal. Extensas calcificaciones en vasos coronarios. No se observan linfonodos mediastínicos aumentado de tamaño. Linfonodos calcificados paratraqueales, subaórticos e hiliares izquierdos. Numerosos linfonodos calcificados axilares derechos. No se identifican lesiones destructivas ni infiltrativas evidentes en el esqueleto torácico. Cambios degenerativos en columna dorsal. Hernia hiatal por deslizamiento.

Impresión:
Pequeño nódulo pulmonar paracisural derecho, indeterminado. Bronquiectasias cilíndricas bilaterales. Ateromatosis aórtica y de vasos coronarios. Hernia hiatal.